Tomografía computada de tórax

Antecedentes:
Tumor trígono retromolar derecho

Hallazgos:
Tráquea y bronquios principales permeables. Estructuras vasculares mediastínicas de trayecto y calibre normales. No se observa linfonodos mediastínicos aumentados de tamaño. No se observan nódulos pulmonares sospechosos. Corazón de tamaño normal. Pericardio fino. Calcificación aislada en arteria coronaria DA.

Impresión:
Sin signos de diseminación intratorácica.